Informe de TC de tórax

Descripción de hallazgos:
Vía aérea principal permeable. No se observan imágenes de condensación. No se observa derrame pleural ni neumotórax. Grandes vasos mediastínicos de calibre conservado, con extensas placas de ateroma parcialmente calcificadas parietales aórticas. Corazón de tamaño normal. Calcificaciones en arterias coronarias. Linfonodos periesofágicos hasta 5 mm y paracardìaco derecho de 5 mm. Nódulo hipodenso tiroideo izquierdo de 8 mm.

Impresión:
Linfonodos periesofágicos y paracardìaco derecho levemente aumentado de tamaño. Ateromatosis cálcica aórtica y de arterias coronarias. Nódulo tiroideo izquierdo.